Tomografía computada de tórax

Hallazgos:
Tráquea y bronquios principales permeables. Extensas opacidades en vidrio esmerilaado comprometiendo ambos campos pulmonares, de predominio a derecha y en el lóbulo superior izquierdo, con relativo respeto subpleural. A derecha, se asocia engrosamiento septal, dando el aspecto de "crazy paving", especialmente hacia el LM. Bronquiectasias y atelectasia del segmento apical y posterior del LSD, y en menor medida del segmento lateral del LM y segmento superior del LID, de aspecto residual. Leve engrosamiento pleural que predomina hacia el aspecto posterior del LID,. S identifica una pequeña calcificación de 5 mm en relación a este. Corazón de tamaño normal. Ateromatosis coronaria. Grandes vasos mediastínicos de trayecto y calibre normales. No se observan linfonodos mediastínicos mayores a 10 mm. Esqueleto torácico sin lesiones traumáticas ni infiltrativas evidentes.

Impresión:
Opacidades en vidrio esmerilado bilaterales, que dado contexto clínico impresionan de origen inflamatorio- infeccioso. Considerar como agente etiológico microorganismos atípicos y pneumocystis jirovecii. Engrosamiento pleural de predominio derecho, que puede estar en contexto de enfermedad de base. Cambios de aspecto cicatricial en segmentos apical y posterior del LSD, lateral del LM y superior del LID. Ateromatosis coronaria. Controlar.